TC de tórax

Descripción de hallazgos:
Àrbol traqueobronquial principal permeable. Pulmones adecuadamente insuflados. No se observa foco de condensación. No se observan nódulos pulmonares sospechosos. Derrame pleural laminar derecho. Superficies pleurales y pericárdica sin alteraciones. Corazón de tamaño normal. Grandes vasos mediastínicos de trayecto normales. El tronco de la arteria pulmonar mide 32 mm. No se observa linfonodos mediastínicos o hiliares aumentados de tamaño. Múltiples adenopatías axilares bilaterales, de hasta 14 mm en su eje menor a izquierda, y hasta 12 mm a derecha. Esqueleto óseo torácico sin lesiones de aspecto traumático o infiltrativo. Edema de los planos musculares de la pared torácica.

Impresión diagnóstica:
Signos de hipertensión pulmonar. Adenopatías axilares bilaterales. Edema de la pared torácica.